Hallazgos:
Vía aérea central permeable. Pulmones adecuadamente insuflados. No se observan focos de condensación. No se observan nódulos. Leve derrame pleural izquierdo. A derecha se identifican algunos focos de engrosamiento pleural de aspecto inespecífico. No se observa neumotórax. Grandes vasos mediastínicos de trayecto y calibre normales. Cavidades cardíacas de tamaño normal. Linfonodos mediastínicos aumentados en número, todos menores de 10 mm. Placas ateromatosas calcificadas en aorta torácica. Cambios degenerativos en columna dorsal con prominentes osteofitos de cuerpos vertebrales.

Impresión:
Leve derrame pleural izquierdo. Engrosamientos pleurales derechos inespecíficos. Ateromatosis aórtica.